TC de tórax

Hallazgos:
Numerosas opacidades focales pulmonares de distribución peribroncovascular, la mayoría de aspecto nodular y con bronquiolograma aéreo. Las lesiones preexistentes no han variado significativamente de tamaño. En el segmento anterior del lóbulo superior derecho ha aparecido una opacidad focal en vidrio esmerilado, de aproximadamente 1,7 cm de diámetro, adyacente a la zona de biopsia previa, y dos opacidades lineales peribronquiales de aproximadamente 7 mm de diámetro. En el lobulo inferior derecho ha aparecido una opacidad focal en vidrio esmerilado de aproximadamente 1,6 cm de diámetro. En el segmento basal lateral del lobulo inferior izquierdo ha aparecido una opacidad nodular de 5,5 mm peribronquiolar. En el segmento apicoposterior del lobulo superior izquierdo han aparecido dos opacidades nodulares peribronquiolares, de aproximadamente 5 mm de diámetro. En el segmento anterior del lobulo superior derecho ha aparecido una opacidad nodular peribronquiolar de 8 mm de diámetro. Imágenes de impactación mucosa en bronquios subsegmentarios levemente dilatados, en ambos campos pulmonares. No han aparecido linfonodos mediastínicos aumentados de tamaño. Las estructuras vasculares mediastínicas no presentan alteraciones, salvo algunas placas calcificadas en las paredes aórticas. Cámaras cardiacas de tamaño normal.

Impresión:
Enfermedad pulmonar multifocal de distribución peribronquial, con aparición de nuevas lesiones,